Hallazgos:
Tubo endotraqueal con su extremo distal a 36 mm de la carina. Se han agregado imágenes de consolidación- atelectasia de la língula y lóbulo medio, así como mayor compromiso atelectásico de los segmentos basales del lóbulo inferior izquierdo. Persisten las atelectasias subsegmentarias basales derechas. Han aumentado discretamente en número y tamaño las opacidades nodulares y los pequeños focos de condensación peribroncovasculares en los segmentos posterior del lóbulo superior derecho y en segmentos basales lateral y posterior del lóbulo inferior derecho. Progresión del derrame pleural izquierdo, actualmente de moderada cuantía. Derrame pleural laminar derecho. Corazón de tamaño normal. No se observa derrame pericárdico. Grandes vasos mediastínicos de trayecto y calibre normal. No se observan linfonodos aumentados de tamaño. Fracturas en arcos costales anteriores bilaterales, de aspecto reciente. No se observa neumotórax. Dos vías venosas centrales izquierdas con extremos en vena braquiocefálica izquierda y otra insinuada en vena cava superior. Sonda de alimentación avanzada a estómago. Cambios de aspecto edematoso en tejido celular subcutáneo de la pared torácica. Resto del estudio sin cambios.

Impresión:
Discreto aumento de las imágenes nodulares y de consolidación pulmonar, sugerentes de un proceso inflamatorio infeccioso. Aumento del compromiso atelectásico de ambos campos pulmonares. Aumento del derrame pleural izquierdo, siendo actualmente moderado. Fracturas costales anteriores bilaterales recientes.